Hallazgos:
Las imágenes quísticas visualizadas en examen previo no presentan variaciones en número ni en tamaño. No han aparecido nódulos, foco de condensación ni signos de enfermedad bronquial. Grandes vasos de calibre y configuración conservada. No se observa linfonodos mediastínicos aumentados de tamaño. Corazón de tamaño normal. En las porciones visibles del abdomen no se observan alteraciones.

Impresión:
Control de quistes pulmonares, sin variaciones al comparar con estudio anterior.